TC DE TÓRAX

Hallazgos. Tráquea y bronquios permeables. No se observan focos de condensación. Enfisema pulmonar de predominio centrolobulillar mayor en la regiones medias y superiores. No se observan focos de condensación. Nódulo de 6 mm en el lóbulo inferior izquierdo (imagen 215). Superficies pleurales normales, sin engrosamiento o derrame. Bandas atelectásicas subsegmentarias basales bilaterales. Aorta y arteria pulmonar de calibre conservado. Placas de ateroma en la pared aórtica Corazón de tamaño normal. No se observan adenopatías mediastínicas o hiliares. Pequeña hernia diafragmática posterior derecha con contenido adiposo. Estructura ósea sin lesiones destructivas o infiltrativas.

IMPRESIÓN:
Enfisema pulmonar. Pequeño nódulo pulmonar izquierdo inespecífico.